Hallazgos:
Tráquea y bronquios fuentes permeables. Engrosamiento de las paredes bronquiales. Leve dilatación bronquial cilíndrica en los lóbulos inferiores y lóbulo medio. Pulmones sin condensación, nódulos, derrame pleural ni neumotórax. No se observa adenopatías. Corazón levemente aumentado de tamaño a expensas de las aurículas. Sin derrame pericárdico. Grandes vasos mediastínicos de trayecto y calibre normal. Ateromatosis calcificada en aorta, vasos supraaórticos y vasos coronarios. Esqueleto torácico sin lesiones infiltrativas ni traumáticas evidentes. Espondilosis de columna dorsal. Pequeña hernia hiatal por deslizamiento. Disminución difusa de la densidad hepática, compatible con esteatosis.

Impresión:
Bronquiectasias bibasales. Cardiomegalia leve. Ateromatosis aortocoronaria. Hernia hiatal.